HALLAZGOS: Arbol tráqueo bronquial principal permeable. En el parénquima pulmonar se observa leve enfisema de distribución centro lobulillar y en lóbulos superiores, asociado a fino patrón reticular, presente en el segmento anterior del lóbulo superior izquierdo donde además se aprecia una gruesa banda atelectásica. Opacidades de aspecto atelectásico en la porción dependiente de ambos lóbulos inferiores. A nivel mediastínico no se advierte adenopatías. Aorta y la arteria pulmonar son de calibre normal. No se observa derrame pleural. Se observa una sonda enteral cursando por el esófago torácico, con su extremo distal dirigido al abdomen.
IMPRESIÓN: Leve enfisema pulmonar. No observo masas pulmonares. Condensación atelectásica bibasal.